Descripción de hallazgos:
Árbol tráqueo bronquial principal permeable. Disminución de volumen del LSD y LM, asociado a bronquiectasias cilíndricas y varicosas y pequeñas calcificaciones parenquimatosas y pleurales de aspecto secuelar, sin variaciones respecto a los exámenes anteriores. Atelectasia parcial lingular. Patrón en mosaico de perfusión de mayor cuantía en bases pulmonares, asociado a dilatación de la arteria pulmonar, mide 34 mm y ramas principales. Tenues opacidades reticulares intra lobulillares bibasales, sin cambios. No se observan opacidades pulmonares nuevas. No se observa derrame pleural. Pericardio sin alteraciones. Corazón de tamaño aumentado, principalmente aurícula derecha. Grandes vasos mediastínicos de trayecto conservado. Placas ateromatosas de la pared aórtica y vasos supra aórticos. Linfonodos paratraqueales inferiores derechos de hasta 8 mm algunos calcificados, sin cambios. No se observa lesiones óseas destructivas en el esqueleto torácico.

Impresión diagnóstica:
Signos de hipertensión pulmonar. Cardiomegalia, severo crecimiento biauricular. Atelectasia cicatricial de LSD y LM, asociado a bronquiectasias, sin cambios respecto a los exámenes anteriores. Ateromatosis aórtica y de vasos supra aórticos.